Tomografía computada de tórax
Hallazgos: Examen técnicamente adecuado, con buena opacificación de la arteria pulmonar y sus ramas. Se observan defecto de llene en la rama arterial del segmento basal anterior del LID, compatible con trombo. Tronco de la arteria pulmonar de 27 mm de diámetro. Cámaras cardiacas de tamaño aumentado globalmente, con relación VD/VI < 1. Defecto de llene en la cavidad del ventrículo izquierdo, hacia su ápex, de 24 x 23 mm. Leve derrame pericárdico. Grandes vasos mediastínicos sin alteraciones. Trombosis de tronco braquicefálico, vena subclavia y yugular interna derechas. Adenopatias paratraqueales inferiores y superiores derechas de hasta 23 mm. Árbol traqueo-bronquial principal permeable. Pulmones adecuadamente insuflados, sin imágenes de condensación ni nódulos. Pequeña banda atelectasica lingular. Leve a moderado derrame pleural derecho y leve izquierdo. Aumento de la atenuación, probablemente edematoso del plano subcutáneo del tóax. Esqueleto torácico sin lesiones traumáticas ni infiltrativas evidentes.
Impresión diagnóstica: Tromboembolismo pulmonar en la rama del segmento basal anterior del LID, sin signos de sobrecarga derecha. Defecto de llene intracavitario del ventrículo izquierdo, que impresiona corresponder a un trombo. Menos posiblemente una masa tumoral. Leve derrame pericárdico. Trombosis de tronco braquicefálico, vena subclavia y yugular interna derechas. Adenopatias paratraqueales derechas, inespecíficas. Pequeña banda atelectasica lingular. Derrame pleural bilateral mayor a derecha.